Tomografía computada de tórax
Descripción de hallazgos: Examen con limitación por artefacto de movimiento. Árbol traqueo bronquial principal permeable. Tenues opacidades en vidrio esmerilado centrilobullillares en língula y segmento basal anteromedial del LII. Pequeños nódulos pulmonares bilaterales no mayores de 5 mm, adosados a la superficie pleural, con aspecto de linfonodos intrapulmonares. Pulmones adecuadamente insuflados. Banda atelectásica segmento inferior de la língula. Superficies pleurales y pericardio sin alteraciones. Corazón de tamaño normal. Grandes vasos mediastínicos de trayecto y calibre normales. No se observan linfonodos mediastínicos aumentados de tamaño. Esqueleto torácico sin lesiones.
Impresión: Opacidades centrolobulillares en língula y LII probablemente por cuadro inflamatorio/infeccioso.. Numerosos nódulos pequeños de aspecto benigno.